TC de tórax

Hallazgos:
Árbol traqueo-bronquial principal permeable. Engrosamiento difuso de las paredes bronquiales y algunas impactaciones mucosas en la vía aérea periférica. Algunos pequeños focos de condensación en lóbulos inferiores, asociados a opacidades parcheadas en vidrio esmerilado bilaterales y nódulos centrolobulillares, algunos con configuración en “árbol en brote” con predominio en LID. Superficies pleurales y pericardio sin alteraciones. Corazón de tamaño normal. Grandes vasos mediastínicos de trayecto y calibre normales. No se observa linfonodos mediastínicos aumentados de tamaño. Esqueleto torácico sin lesiones.

Impresión:
Signos de bronquiolitis infecciosa bilateral.